TC de tórax
Descripción de hallazgos: Examen técnicamente adecuado, con buena opacificación de la arteria pulmonar y sus ramas. No se observan defectos de llene categóricos en el árbol arterial pulmonar compatibles con trombos. Tronco de la arteria pulmonar de 25 mm de diámetro. Cámaras cardiacas de tamaño conservado, con relación VD/VI < 1. Dilatación leve de la aorta ascendente en este estudio no gatillado, mide 38 mm. Restantes grandes vasos mediastínicos de calibre normal. Mínima ateromatosis calcificada de vasos supraaórticos. No se observan linfonodos mediastínicos aumentados de tamaño. Nódulo hipodenso del lóbulo tiroideo derecho de 11 mm. Superficies pleurales y pericardio sin alteraciones. Árbol traqueo-bronquial principal permeable. Leve engrosamiento bronquial difuso. Opacidades reticulares posteriores bilaterales, posiblemente hipoventilatorias. Opacidad en banda lingular. Fractura por aplastamiento del cuerpo vertebral de L1, con retropulsión de su pared posterior y con un fragmento óseo que ocupa el canal medular en un 50%. Otra fractura por aplastamiento del cuerpo vertebral de T3, sin retropulsión de su pared posterior. Discreto aplastamiento vertebral de T4. Fractura proximal del cuerpo esternal, de rasgo transversal, impactada y con desplazamiento anterior de 6 mm del fragmento distal, de aspecto no reciente. En las porciones visibles del abdomen se identifica una lesión hipodensa renal derecha.
Impresión diagnóstica: Examen sin evidencias de tromboembolismo pulmonar. Opacidad parenquimatosa lingular, de aspecto atelectásico. Engrosamiento bronquial difuso sugerente de enfermedad de la vía aérea. Fractura por aplastamiento del cuerpo vertebral de L1, con retropulsión de su pared posterior y ocupación del canal medular por un fragmento óseo. Fractura por aplastamiento de T3. Fractura esternal no reciente, desplazada. Nódulo tiroideo hipodenso derecho.